TC de tórax
Hallazgos: Examen técnicamente adecuado, con buena opacificación de la arteria pulmonar y sus ramas. Defecto de llene central e hipodenso en la rama de la arteria pulmonar para el lóbulo superior derecho que se extiende hacia los segmentos anterior y posterior y ramas segmentarias y determina leve dilatación vascular. Tronco de la arteria pulmonar de 24 mm. Corazón de tamaño normal, con relación VD VI mayor a 1. Calcificaciones en vasos coronarios. Restantes grandes vasos mediastínicos de calibre normal. Ateromatosis aórtica y de troncos supraaórticos. Vía aérea central permeable. No se identifican focos de condensación ni nódulos sospechosos. No se observa derrame pleural ni pericárdico. No se aprecian adenopatías mediastínicas. Esqueleto torácico sin lesiones óseas traumáticas ni destructivas.
Impresión: Tromboembolismo pulmonar en arteria lobar superior derecha y ramas segmentarias de aspecto agudo, con algunos signos sugerentes de sobrecarga ventricular derecha. Ateromatosis aórtica y coronaria.